Informe de TC de tórax

Hallazgos:
Árbol traqueobronquial principal permeable. No se observan focos de condensación. Nódulo solido de 3 mm en segmento basal posterior izquierdo (imagen 207), sin cambios significativos. No se identifican otros nódulos pulmonares mayores de 3 mm ni tampoco han aparecido nuevos nódulos. Superficie pleural y pericardio sin alteraciones. Pequeño defecto en el aspecto posterior del hemidiafragma izquierdo, con protrusión de tejido adiposo. Grandes vasos mediastínicos de calibre normal. Algunas calcificaciones parietales en aorta. Origen común de la arteria carótida izquierda y el tronco braquicefálico. Corazón de tamaño normal. No se observa linfonodos mediastínicos aumentados de tamaño. Esqueleto torácico sin lesiones traumáticas ni destructivas evidentes. Cambios degenerativos en segmentos torácicos bajos y lumbares.

Impresión diagnóstica:
Pequeña nódulo solido izquierdo, indeterminado, sin cambios respecto a controles previos disponibles. No han aparecido nuevos nódulos pulmonares. Leve ateromatosis aortica. Hernia de Bochdalek izquierda.